TC de tórax
Hallazgos: Tráquea y bronquios principales permeables. Pulmones bien insuflados. No se identifican focos de condensación, derrame pleural ni neumotórax. No se observan nódulos pulmonares. Silueta cardíaca de tamaño normal. Grandes vasos mediastínicos de calibre conservado, sin alteraciones. No se observan linfonodos mediastínicos mayores de 10 mm. En particular, no se observan alteraciones esofágicas evidentes. Incidentalmente, se identifican granulomas densamente calcificados en el parénquima hepático y esplénico.
Impresión diagnóstica: Examen sin hallazgos de significado patológico.